TC de tórax
Hallazgos: Tráquea y bronquios fuentes permeables. Bronquiectasias cilíndricas en lóbulo superior derecho, lóbulo medio, língula y lóbulo inferior izquierdo. Fenómenos de impactación mucosa en su interior y en vía aérea distal. Opacidades de relleno alveolar y en vidrio esmerilado pulmonares bilaterales de predominio peribroncovascular, asociadas a densidades nodulares centrolobulillares, algunas con distribución en árbol en brote, la mayoría en relación a las bronquiectasias descritas. Pequeños focos de condensación periféricos en lóbulo medio, língula y lóbulo inferior izquierdo. Algunos nódulos pulmonares de hasta 4 mm en el segmento basal lateral del lóbulo inferior izquierdo. Pericardio y superficies pleurales sin alteraciones. Corazón de tamaño normal. Grandes vasos mediastínicos de calibre y trayecto normales. Linfonodos mediastínicos de tamaño normal. Linfonodos hiliares bilaterales de hasta 8 mm. Esqueleto torácico sin alteraciones.
Impresión: Bronquiectasias bilaterales y signos de bronquiolitis infecciosa. Pequeños nódulos pulmonares izquierdos de naturaleza indeterminada.